Informe de TC de tórax
Hallazgos: Árbol traqueo-bronquial principal permeable. Signos de lobectomía inferior izquierda. Opacidades reticulares de aspecto cicatricial en língula, sin cambios. Nódulo sólido de 4 mm (Imagen 56) paracisural derecho. Nódulo en vidrio esmerilado en segmento ápico-posterior del lóbulo superior izquierdo de 6 mm (Imagen 38). Nódulo sólido en el segmento superior del lóbulo inferior izquierdo de 6 mm (Imagen 54). Nódulo en vidrio esmerilado de 4 mm en el segmento basal posterior del lóbulo inferior izquierdo (imagen 61). Todos los nódulos descritos no presentan cambios con respecto a estudio previo. No han aparecido nuevos nódulos. No se observan focos de condensación. Superficies pleurales y pericardio sin alteraciones. Corazón de tamaño normal. Grandes vasos mediastínicos de trayecto y calibre normales. No se observan linfonodos mediastínicos aumentados de tamaño. Esqueleto torácico sin lesiones traumáticas ni infiltrativas evidentes. Espondilosis dorsal. Disminución difusa de la densidad hepática compatible con esteatosis difusa. Hernia hiatal. Material de sutura en mediastino medio.
Impresión: Control de cáncer de pulmón operado. Nódulos pulmonares estables en número y tamaño.